Informe de TC de tórax
Hallazgos: Vía aérea principal permeable. Moderado derrame pleural bilateral, lo que determina atelectasia parcial de los lóbulos inferiores. No se identifica nódulos pulmonares mayores de 5 mm en los segmentos evaluable del pulmón. Grandes vasos mediastínicos de calibre conservado, con algunas placas calcificadas parietales aórticas. Corazón de tamaño normal. Mínima cantidad de líquido pericárdico. Linfonodos mediastínicos de tamaño normal. Pequeño linfonodo paracardíaco derecho de 5 mm, inespecífico. Catéter central derecho con extremo distal en vena cava superior. Esqueleto torácico sin lesiones traumáticas, destructivas.
Impresión diagnóstica: Moderado derrame pleural bilateral. Ateromatosis aórtica.